Descripción de hallazgos:
Se obtiene adecuada opacificación de la arteria pulmonar y sus ramas principales, no identificando defectos de llene sugerentes de tromboembolismo pulmonar. Corazón de tamaño normal, con adecuada relación de las cámaras ventriculares (VD / VI con relación menor a 1). Tronco de la arteria pulmonar de calibre normal, mide 22 mm. Arteria bronquial dilatada, mide 4 mm y nace del arco aórtico. Aorta torácica de calibre conservado, sin alteraciones parietales significativas. Como variante anatómica se observa una arteria subclavia derecha aberrante de curso retro esofágico. Arteria vertebral derecha de aspecto hipoplásico. Árbol traqueo-bronquial principal permeable. Pulmones sin imágenes de condensación. Algunas opacidades tenues en vidrio esmerilado hacia el aspecto posterior de ambos lóbulos inferiores, que pueden ser de origen hipoventilatorio. Múltiples nódulos pulmonares sólidos bilaterales, de distribución aleatoria, los de mayor tamaño miden hasta 11 mm y se ubican en el segmento anterior del lóbulo superior izquierdo y en el segmento superior del lóbulo inferior derecho. Superficies pleurales y pericardio sin alteraciones. Múltiples adenopatías paratraqueales inferiores bilaterales, subcarinales, subaórticas e hiliares bilaterales de hasta 20mm. Adenopatías retrocrurales derechas de hasta 10 mm. Pequeñas lesiones hipodensas en manubrio esternal de hasta 7 mm, no caracterizables por este estudio dado su pequeño tamaño.

Impresión:
Numerosos nódulos pulmonares bilaterales, de probable origen metastásico. Adenopatías mediastínicas e hiliares bilaterales de aspecto secundario. Dilatación de arterias bronquiales. Arteria subclavia derecha aberrante. Lesiones óseas en manubrio esternal, no caracterizables por este estudio.